HALLAZGOS:
Vía aérea principal permeable. No se observa condensaciones. Enfisema pulmonar paraseptal sustancial. Vidrio esmerilado periférico en los lóbulos inferiores asociado a aisladas bronquiolectasias por tracción, sin panalización, que ha permanecido sin cambios significativos respecto a examen previo. Los nódulos pulmonares sólidos bilaterales no han variado en número ni tamaño, el mayor mide 7 mm subpleural en el segmento superior del lóbulo inferior izquierdo. No se observa derrame pleural. Grandes vasos mediastínicos de calibre normal. Calcificaciones parietales aórticas y en el origen de los troncos supraaórticos. Corazón de tamaño normal, no se observa derrame pericárdico. Adenopatía subaórtica de 13 mm. Pequeña hernia hiatal por deslizamiento. Calcificación mamaria derecha. No se observa lesiones óseas destructivas. Cálculo calcificado en el lumen vesicular. Pequeña imagen focal hipodensa posiblemente quística en el segmento hepático II y otra similar de 11 mm en el riñón derecho.

IMPRESIÓN:
Enfisema asociado a enfermedad pulmonar difusa con mínima fibrosis, impresiona en contexto de hábito tabáquico, sin variaciones significativas. Nódulos pulmonares bilaterales de naturaleza indeterminada, estables. Adenopatía subaórtica, inespecífica. Ateromatosis aórtica. Colelitiasis.